TC de tórax

Hallazgos:
Árbol traqueobronquial principal permeable. Grandes vasos mediastínicos de trayecto y calibre normal. No se observa linfonodos mediastínicos aumentados de tamaño. Se observan al menos 18 nódulos pulmonares menores de 3 mm distribuidos en ambos lóbulos superiores e inferiores. No se observa derrame pleural. Corazón de tamaño normal. Ateromatosis aórtica, con algunas calcificaciones parietales. Ateromatosis de arterias coronarias. Calcificaciones de la válvula aórtica.

Impresión:
Pequeños nódulos pulmonares de naturaleza indeterminada. Ateromatosis aórtica y coronaria. Calcificaciones en válvula aórtica.